Informe de TC de tórax
Hallazgos: Árbol traqueo bronquial permeable. No se observa focos de condensación. Escaso vidrio esmerilado periférico en los segmentos superior y basal posterior del lóbulo inferior derecho. Leve engrosamiento septal subpleural en el lóbulo medio, inespecífico. Opacidad pulmonar focal de bordes irregulares, con pequeños quistes, que mide 14 mm aproximadamente, en relación al bronquio para el segmento basal anteromedial de lóbulo inferior izquierdo (imagen 196). Superficies pleurales y pericardio sin alteraciones. Corazón de tamaño normal. Grandes vasos mediastínicos de trayecto normal, permeables, leve dilatación focal del istmo aórtico hasta 35 mm. Placas de ateroma parcialmente calcificadas aórticas, en troncos supraaórticos y calcificaciones coronarias. No se observan linfonodos mediastínicos aumentados de tamaño. Cambios degenerativos de la columna dorsal, hemangioma en cuerpo vertebral de T9. No se observan lesiones óseas agresivas del esqueleto torácico. Leve aumento de tamaño difuso de la glándula tiroides.
Impresión: Opacidad pulmonar focal del lóbulo inferior izquierdo, de naturaleza indeterminada. Indispensable controlar en 3-6 meses. Foco de vidrio esmerilado del lóbulo inferior derecho, inespecífico. Ateromatosis aortocoronaria. Bocio difuso.